Tomografía computada de tórax

Descripción de hallazgos:
Tráquea y bronquios principales permeables. Múltiples nódulos pulmonares bilaterales, de distintos tamaños y de distribución azarosa, algunos cavitados conocidos y otros con nuevas cavitaciones. El nódulo de mayor tamaño localizado en segmento basal lateral del lóbulo inferior izquierdo ha disminuido de tamaño, actualmente mide 20 mm, mientras que en los restantes nódulos presentan estabilidad de tamaño. No se han agregado nuevos nódulos ni focos de condensación. Superficies pleurales sin alteraciones. Corazón de tamaño normal. Pericardio fino. Grandes vasos mediastínicos de calibre normal. Leve ateromatosis aórtica con extensión a vasos supraaórticos. Arteria subclavia derecha aberrante, como variante anatómica. Catéter reservorio de quimioterapia en región pectoral derecha con extremo en vena cava superior. No se observan linfonodos aumentado de tamaño. Esqueleto torácico sin lesiones destructivas.

Impresión:
Disminución de tamaño del nódulo pulmonar de mayor tamaño. Restantes nódulos pulmonares presentan estabilidad de tamaño. Resto del estudio sin cambios significativos.